Descripción de hallazgos:
Árbol tráqueo bronquial principal permeable. Con algunas secreciones en la tráquea y bronquios principales. No se observa focos de condensación. No se observan nódulos pulmonares sospechosos. Persiste el tenue vidrio esmerilado periférico, en el lóbulo inferior derecho sin cambios. Ateletasias subsegmentarias en la língula y en el lóbulo inferior derecho. Mínimo enfisema paraseptal apical bilateral sin cambios. Superficies pleurales y pericardio sin alteraciones. Corazón aumentado de tamaño. Grandes vasos mediastínicos de calibre y trayecto habituales. Ateromatosis aórtica y de vasos supra aórticos. Ateromatosis cálcica de arterias coronarias. No se identifican linfonodos mediastínicos aumentados de tamaño. No se observa lesiones óseas infiltrativas. Reservorio de quimioterapia pectoral derecho con catéter con extremo distal en vena cava superior. Hernia diafragmática posterior izquierda con contenido adiposo. Fracturas costales izquierdas antiguas.

Impresión diagnóstica:
Examen sin evidencias de diseminación torácica de primario conocido. Cardiomegalia. Ateromatosis cálcica aorto coronaria y de vasos supra aórticos. Leve enfisema pulmonar. Vidrio esmerilado y reticulado en el lóbulo inferior derecho, inespecífico, sin cambios.